Descripción de hallazgos: Árbol tráqueo-bronquial principal permeable. Grandes vasos mediastínicos de trayecto y calibre normal. Pulmones bien insuflados, sin áreas de condensación. Nódulos sólidos en el segmento anterior del lobulo superior izquierdo y posterior basal del lobulo inferior izquierdo, subpleural, de 9 y 7mm respectivamente. Pequeños nódulos menores a 2mm calcificados en el segmento lateral basal del lobulo inferior izquierdo y apical del lobulo superior derecho. Engrosamiento reticular intralobulillar, asociado a áreas con densidad en vidrio esmerilado y bronquiolectasias por tracción de distribución periférica. Áreas de enfisema centrolobulillar periféricas. En ambos lóbulos superiores se observan bandas atelectasicas de aspecto cicatricial. No se observa linfonodos mediastínicos aumentados de tamaño. Corazón de tamaño normal. Estructura ósea sin alteraciones.
Impresión: Enfermedad pulmonar intersticial difusa con elementos fibróticos, sin patrón típico de UIP. Nódulos pulmonares de aspecto indeterminado. Nódulos calcificados de aspecto benigno. Bandas atelectasicas de aspecto secuelar en lobulos superiores.